Tomografía computada de tórax

Descripción de hallazgos:
Árbol tráqueo-bronquial principal permeable. Traquea de trayecto tortuoso, con dos acodaduras en las que se produce una disminución de calibre relativo. Grandes vasos mediastínicos de trayecto normal. Disminución de volumen pulmonar con extenso panal de abejas difuso bilateral mayor a derecha, asociado a áreas de retículo, bronquiectasias y bronquiolectasias por tracción. Pequeños nódulos pulmonares izquierdos menores de 3 mm. Nódulo pulmonar derecho de 2 mm en el segmento superior del lóbulo inferior completamente calcificado, de aspecto benigno. No se observa derrame pleural. No se observa linfonodos mediastínicos aumentados de tamaño. Pequeños linfonodos hiliares izquierdos calcificados. Corazón aumentado de tamaño. Calcificación del anillo valvular aórtico. Ateromatosis cálcica de aorta, ramas principales y arterias coronarias. Dilatación del tronco de la arteria pulmonar, mide hasta 34 mm de diámetro.

Impresión:
Fibrosis pulmonar con patron UIP. Signos de hipertensión pulmonar. Pequeños nódulos pulmonares de naturaleza indeterminada. Ateromatosis aórtica y de arterias coronarias. Cardiomegalia.